Hallazgos:
Placas de ateroma en la pared aórtica Hematoma intramural de la aorta descendente distal a la arteria subclavia izquierda que se transforma en disección clásica desde aorta supradiafragmática hasta el nivel inmediatamente distal a las arterias renales. Máximo diámetro aortico de 37 mm. Tronco celiaco, arteria mesentérica superior y arteria renal izquierda nacen del lúmen verdadero. Arteria renal derecha nace del lúmen falso. Medidas (mm) Anillo valvular 22 Porción sinusal 32 Union sinotubular 28 Aorta ascendete proximal 37 Aorta ascendente distal 35 Arco transverso 33 Cayado distal 33 Istmo 36 Aorta descendente medio 33 Aorta supradiafragmática 37 Aorta infradiafragmática 35 Aorta a nivel de tronco celiaco 33 Aorta a nivel de AMS 32 Aorta nivel renal 30 Arteria renal derecha 7 Arteria renal izquierda 7 Aorta infrarrenal 25 Nódulo tiroideo istmico de 16 mm No se observan cambios significativos al comparar con estudio anterior.

Impresión diagnóstica:
1. Hematoma intramural en aorta descendente con transformación a disección clásica a nivel supradiafragmático (B de Stanford) sin cambios significativos al comparar con estudio previo.